Informe de TC de tórax

Hallazgos:
Árbol traqueo-bronquial principal permeable. Escasas atelectasias subsegmentarias bibasales. No se identifican imágenes de condensación ni nódulos sospechosos. Superficies pleurales y pericardio sin alteraciones. Corazón de tamaño normal. Grandes vasos mediastínicos de trayecto y calibre normales. Tejido tímico en mediastino anterior, sin cambios. Persiste sin cambios significativos la adenopatía paraesofágica izquierda, mide 15 mm en su eje menor. Esqueleto torácico sin lesiones destructivas. El resto del estudio no muestra nuevos hallazgos de relevancia para consignar,

Impresión:
Adenopatía paraesofágica izquierda sin cambios.